Tomografía computada de tórax
Hallazgos: Árbol traqueo-bronquial principal permeable. Engrosamiento de las paredes bronquiales, con bronquiectasias quísticas en LM y língula y otras cilíndricas en las bases pulmonares, con impactación mucosa. Algunos nódulos sólidos derechos de hasta 6 mm. (A derecha imágenes: 53, 119, 183(2), 199(2), 216 y 204). Pulmones con patrón de atenuación en mosaico pulmonar bilateral, con opacidades parcheadas en vidrio esmerilado y algunas zonas hipodensas con disminución de las estructuras vasculares. Engrosamiento de los septos interlobulillares y algunas bronquiolectasias por tracción de predominio periferico y basal. Pequeños quistes pulmonares aislados en los lóbulos inferiores. Sin imágenes de condensación. Bronquiectasias y atelectasia crónica de los segmentos medial del lóbulo medio y lingular. Leve enfisema paraseptal. Superficies pleurales sin alteraciones. Derrame pericárdico laminar. Cardiomegalia a expensas de crecimiento auricular. Calcificaciones en el anillo mitral. Grandes vasos mediastínicos de trayecto y calibre normales. Ateromatosis cálcica aortocoronaria y de troncos supraaórticos. Linfonodos paratraqueales inferiores derechos hasta 11 mm, tenuemente calcificados. Pequeña hernia hiatal por deslizamiento. Cambios degenerativos de la columna dorsolumbar, sin lesiones infiltrativas.
Impresión diagnóstica: Enfermedad intersticial difusa con algunos elementos de fibrosis inconsistente con UIP. Dadas sus características, considerar neumonitis por hipersensibilidad. Nódulos pulmonares derechos, inespecíficos. Bronquiectasias bilaterales. Mínimo enfisema pulmonar. Cardiomegalia. Ateromatosis aortocoronaria. Pequeña hernia hiatal.